TC de tórax
Hallazgos: Moderado enfisema subcutáneo axilar y cervical izquierda, asociado a leve neumomediastino superior. Árbol tráqueo-bronquial principal permeable. Grandes vasos mediastínicos de trayecto y calibre normal. Pulmones sin imágenes de condensación. Nódulo pulmonar de 4 mm en segmento basal lateral del LLI. Bandas atelectasicas subsegmentarias bibasales. No se observa derrame pleural. No se observa linfonodos mediastínicos aumentados de tamaño. Corazón de tamaño normal.
Impresión diagnóstica: Moderado enfisema subcutáneo axilar y cervical izquierdo. Neumomediastino superior. Nódulo pulmonar de carácter inespecifico.